Informe de TC de tórax
Hallazgos: Árbol traqueo bronquial principal permeable, sin engrosamientos parietales. Parénquima pulmonar sin imágenes de condensación ni nódulos mayores a 4 mm. Mínimo enfisema paraseptal apical bilateral. Patrón en mosaico pulmonar bilateral con algunas áreas de atrapamiento aéreo bilaterales de predominio basal izquierdo. Corazón de tamaño normal. No se observa derrame pericárdico. Tronco de la arteria pulmonar dilatado, que mide 34 mm. Restantes vasos mediastínicos son de trayecto y calibre normales. Algunas calcificaciones parietales en la aorta descendente. No se observan linfonodos mediastínicos aumentados de tamaño. No se observa derrame pleural. Esqueleto torácico sin lesiones destructivas. Cálculo vesicular calcificado de 17 mm.
Impresión: Signos de obstrucción de la vía aérea distal, mayor en el LII. Dilatación del tronco de la arteria pulmonar. Colelitiasis.